Hallazgos:
Ascenso del hemidiafragma derecho. Árbol tráqueo-bronquial principal permeable. Signos de edema del intersticio axial y periferico. Grandes vasos mediastínicos de trayecto y calibre normal. Arteria pulmonar mide 29 mm, aorta ascendente 28 mm y descendente de 25 mm. Catéter subclavio izquierdo cuyo extremo distal se ubica en aurícula derecha. Pulmones bien insuflados, sin imágenes de condensación ni nódulos. No se observa derrame pleural. Linfonodo paratraqueal superior derecho de 11 mm. Otros linfonodos mediastínicos menores a 10 mm en diámetro menor. Adenopatías axilares bilaterales la mayor de 21 mm a izquierda. Corazón de tamaño normal. Derrame pericárdico laminar.

Impresión:
Adenopatías axilares y paratraqueal superior derecha, compatibles con diagnóstico de referencia